Informe de TC de tórax
Hallazgos: Se obtuvo adecuada opacificación de territorio de la arteria pulmonar y sus ramas, observando un tronco de la arteria pulmonar, de calibre normal (23 mm) y adecuada permeabilidad de las ramas hasta el nivel segmentario. Aorta torácica con signos de cirugía de revascularización, puentes aorto coronarios que se observan permeables, no hay signos de disección ni hematoma mural. Ateromatosis mixta que predomina el en arco y el segmento ascendente. Tronco arterial braquiocefálico permeable, al igual que la carótida común izquierda, en la subclavia izquierda se observa un stent ampliamente permeable. Corazón de tamaño normal, derrame pericárdico laminar. Neumotórax izquierdo de moderada cuantía (aproximadamente 40%). Que determina desplazamiento de estructuras vasculares mediastínica extenso enfisema de partes blandas del cuello y hemitórax derecho. Derrame pleural bilateral de leve cuantía. Atelectasia basal izquierda.
Impresión: Sin evidencias de tromboembolismo. Neumotórax izquierdo. Extenso enfisema de partes blandas. Ateromatosis aórtica. Atelectasia bi basal.